Descripción de hallazgos:
Arbol traqueobronquial principal permeable. Grandes vasos mediastínicos de calibre normal Enfisema paraseptal bilateral de predominio en lóbulos superiores. Grandes vasos mediastínicos de calibre normal Opacidades reticulares con bronquiolectasias por tracción y panalización (signo de fibrosis), de predominio periférico y gradiente apicocaudal, asociado a disminuición del volumen pulmonar bilateral. Condensación en el segmento basal lateral y posterior del LID y segmento apical del LSD, comprometiendo parcialmente las zonas de fibrosis. Adenopatías paratraqueales superiores derechas y subcarinales de hasta 13 mm. No se observa derrame pleural o neumotórax. Corazón de tamaño normal.. Calcificaciones valvulares aórticas.

Impresión diagnóstica:
Enfermedad pulmonar intersticial difusa fibrótica. Focos de condensación en los segmentos mencionados. El diagnóstico diferencial incluye neumonia infecciosa, neumonia organizada y neoplasia multifocal. Enfisema pulmonar bilateral Calcificaciones en el plano valvular aortico.